Hallazgos: Pequeño foco de condensación en el segmento basal posterior y lateral del lóbulo inferior derecho, basal posterior del lóbulo inferior izquierdo, basal antero-medial del lóbulo inferior izquierdo y medial del lóbulo medio, que se asocian a engrosamiento bronquial y bronquiolar difuso en estos mismos lóbulos y en los lóbulos superiores, mayor a derecha, asociado a numerosas opacidades nodulares con morfología de árbol en brote. Leve dilatación bronquial en los lóbulos inferiores. Derrame pleural marginal derecho. Grandes vasos de trayecto y calibre conservado. Corazón de tamaño normal. Leve derrame pericárdico. Linfonodos hiliares y mediastínicos normales.
Impresión: Focos de condensación basal bilateral asociado a bronquiolitis infecciosa extensa.